TC DE TÓRAX

HALLAZGOS:
Vía aérea principal permeable. No se observan focos de condensación. Persiste nódulo pulmonar sólido de 6 mm en segmento basal lateral del lóbulo inferior izquierdo, sin cambios de tamaño. No han aparecido nuevos nódulos. No se observa derrame pleural. Grandes vasos mediastínicos de calibre y trayecto conservados. Corazón de tamaño normal. Linfonodos mediastínicos de tamaño normal. Pequeñas hernias diafragmáticas posteriores, con contenido adiposo. Calcificación mamaria derecha e imágenes focales hepáticas de aspecto quístico, sin cambios.

IMPRESIÓN:
Nódulo pulmonar izquierdo estable en tamaño desde noviembre del 2011.